TC de tórax
Descripción de hallazgos: No se observan defectos de llene en el árbol arterial pulmonar compatibles con trombos. Tronco de la arteria pulmonar de 29 mm de diámetro. Cámaras cardiacas de tamaño conservado, con relación VD/VI < 1. Grandes vasos mediastínicos sin alteraciones. No se observan linfonodos mediastínicos aumentados de tamaño. Superficies pleurales y pericardio sin alteraciones. Árbol traqueo-bronquial principal permeable con leve engrosamiento de las paredes bronquiales. Atelectasias subsegmentarias en la língula y el lóbulo medio. Opacidades nodulares centrolobulillares y en vidrio esmerilado, subpleurales, bilaterales, de predominio a derecha. Nódulo de 6mm (imagen 174) en el segmento basal lateral del lóbulo inferior derecho. Esqueleto torácico sin lesiones traumáticas ni infiltrativas evidentes.
Impresión: Examen sin evidencias de tromboembolismo pulmonar. Opacidades en vidrio esmerilado y centrolobulillares subpleurales que podrían estar en contexto de enfermedad intersticial relacionada al tabaco. Nódulo en el lóbulo inferior derecho de aspecto indeterminado. Atelectasias subsegmentarias en la língula y el lóbulo medio.